Tomografía computada de tórax
Descripción de hallazgos: Árbol tráqueo-bronquial principal permeable, sin imágenes de condensación. Algunas atelectasias subsegmentaria basales bilaterales y en el lóbulo medio. Dos nódulos han disminuido su tamaño, El nódulo que medía 6mm en examen previo (imagen 93) mide de 4 mm, y otro subpleural basal izquierdo disminuyó también de 6 a 4 mm. (imagen 92). Resto de los nódulos son muy pequeños y se mantienen estables en tamaño y morfología. No se observan nuevos nódulos. Superficies pleurales y apicales sin alteraciones. Corazón de tamaño normal. Grandes vasos mediastínicos de trayecto y calibre normal. No observo linfonodos mediastínicos aumentados de tamaño. Esqueleto torácico sin lesiones óseas traumáticas ni destructivas.
Impresión diagnóstica: Nódulos pulmonares bilaterales, algunos de menor tamaño que en estudio previo.